Tomografía computada de tórax

Hallazgos:
Árbol traqueobronquial principal permeable. Tiroides severamente aumentada de tamaño en forma difusa. Foco de condensación y atelectasia del lóbulo inferior derecho. pequeños focos periféricos de relleno alveolar del segmento posterior del LSD. Derrame pleural bilateral moderado. Grandes vasos mediastínicos sin alteraciones. Línea venosa central con extremo distal en vena cava superior. Se observan algunas adenopatías prevasculares de hasta 15 mm. y numerosos linfonodos paratraqueales inferiores. Corazón levemente aumentado de tamaño.

Impresión:
Foco de condensación del lóbulo inferior derecho, asociado a derrame pleural bilateral. Bocio difuso severo, se sugiere caracterizar con ultrasonido.